TC de tórax

Descripción de hallazgos:
Vía aérea principal permeable. Varios nódulos pulmonares bilaterales de distribución aleatoria, de predominio en lóbulos superiores asociados a algunas opacidades en vidrio esmerilado tenues De predominio peribroncovascular. No se observa focos de condensación. Trazas de enfisema centrolobulillar. No se observa derrame pleural. Falta de representación de la vena yugular interna derecha, posiblemente por secuelas de trombosis. Restantes vasos del mediastino permeables y de calibre conservado. Corazón de tamaño normal. No se observa derrame pericárdico. No se observa adenopatías. Esqueleto torácico sin lesiones infiltrativas.

Impresión:
Nódulos y pequeños focos de vidrio esmerilado pulmonares bilaterales, que pueden ser origen inflamatorio - infeccioso.